Informe de TC de tórax

Hallazgos:
Árbol traqueo bronquial principal permeable, con escasas secreciones traqueales. Algunos tapones mucosos subsegmentarios. Foco de condensación de base pleural en el segmento superior del lóbulo inferior derecho que no realza significativamente con contraste, y se asocia a dos pequeños nódulos satélites. Se asocia a una falta de representación de la arteria para el mismo segmento poco después de su nacimiento en este estudio no dirigido. Bronquiectasias varicosas y quísticas en lóbulo inferior izquierdo, la de mayor tamaño presenta un engrosamiento parietal en su aspecto lateral asociado algunas opacidades lineales que contactan la pleura. Bronquiectasias por tracción subpleurales en lóbulos inferiores. Discretas dilataciones bronquiales en otros segmentos. Nódulo subpleural de 5 mm en segmento basal posterior del LII (imagen 237). Pequeños nódulos calcificados benignos. Atelectasias subsegmentarias del lóbulo medio y língula. Hernia de Morgagni que contiene tejido adiposo y se extiende ocupando gran parte del mediastino anterior, sin signos de complicación. Superficies pleurales y pericardio sin alteraciones. Grandes vasos mediastínicos de trayecto y calibre normales, calcificaciones en aorta y troncos supraaórticos. Corazón de tamaño normal. Calcificaciones coronarias. No se observan linfonodos mediastínicos aumentados de tamaño. Tampoco hay evidencia de lesiones óseas de aspecto agresivo. Cambios degenerativos multisegmentarios de la columna cervicodorsal.

Impresión diagnóstica:
Falta de representación de la arteria segmentaria superior del lóbulo inferior derecho asociada a foco de condensación cuneiforme en el mismo segmento. Estos hallazgos son sugerentes de tromboembolismo pulmonar segmentario asociado a un infarto en este estudio no dirigido. Bronquiectasia quística en lóbulo inferior izquierdo con engrosamiento parietal que se sugiere controlar. Ateromatosis aortocoronaria y supraaórtica. Hernia de Morgagni sin signos de complicación.